TC de tórax

Hallazgos:
Examen técnicamente adecuado, con buena opacificación de la arteria pulmonar y sus ramas. No se observan defectos de llene en el árbol arterial pulmonar compatibles con trombos. Tronco de la arteria pulmonar de 26 mm de diámetro. Cámaras cardiacas de tamaño conservado, con relación VD/VI < 1. Grandes vasos mediastínicos sin alteraciones. Persisten adenopatías hiliaresbilaterales y subcarinales. Banda atelectásica subsegmentaria basal izquierda. No se observan derrame pleural ni pericárdico. Árbol traqueo-bronquial principal permeable. No se observa imágenes de condensación. Persiste nódulo sólido de 5 mm en el segmento basal anterior del lóbulo inferior derecho (serie 2, imagen 151). Persiste nódulo en vidrio esmerilado de 4 mm lóbulo superior izquierdo (serie 2, imagen 92). No han aparecido nódulos pulmonares de aspecto sospechoso. Esqueleto torácico sin lesiones. Adenopatías axilares bilaterales, mayores a izquierda de hasta 17 mm.

Impresión:
Examen sin evidencias de tromboembolismo pulmonar. Nódulos pulmonares bilaterales de aspecto indeterminado, con estabilidad en número y tamaño. Adenopatías hiliares bilaterales, subcarinales y axilares, sin cambios significativos.